Descripción de hallazgos:
Se obtuvo adecuada representación de territorio de arteria pulmonar con la inyección de medio de contraste. El tronco de la arteria pulmonar tiene un calibre de 2 cm, no se encontró defectos de llene hasta nivel segmentario. La relación de diámetro entre ventrículo derecho y ventrículo izquierdo es menor a 1. Extensas calcificaciones de la aorta y las arterias coronarias. No observo adenopatías mediastínicas. Tráquea y bronquios principales permeables, oclusión de bronquio interlobar derecho por material espumoso con aspecto de secreciones, con opacidades de relleno alveolar a distal en el lóbulo inferior ipsi lateral. Nódulo densamente calcificado, de 10 mm en lóbulo inferior derecho. Nódulo suprarenal izquierdo de 14 mm., con densidad espontánea de -5 UH

Impresión:
Examen sin evidencias de trombo embolismo pulmonar. Oclusión de bronquio interlobar derecho por tapón mucoso y focos de relleno alveolar a distal. Acentuada ateromatosis aorto coronaria. Adenoma suprarenal izquierdo.